TOMOGRAFÍA COMPUTADA DE TÓRAX

HALLAZGOS:
Tráquea y bronquios permeables, de calibre conservado. Leve engrosamiento bronquial bilateral. Parénquima pulmonar sin foco de condensación ni nódulos mayores de 3 mm. En el segmento lateral del lóbulo inferior derecho se observan algunas opacidades nodulares peribronquiales que sugieren cambios inflamatorios de la vía aérea distal. No se observa derrame pleural. Grandes vasos de trayecto y calibre conservado. Corazón de tamaño normal. Pericardio sin alteraciones. Linfonodos hiliares y mediastínicos normales.

IMPRESIÓN:
Las alteraciones visibles en el segmento lateral del lóbulo inferior derecho, sugieren un compromiso inflamatorio-infeccioso de la vía aérea distal.